HALLAZGOS: Árbol tráqueo bronquial principal permeable. Escasas secreciones traqueales. No se observan imágenes de condensación, ni nódulos pulmonares sospechosos. Superficies pleurales y pericardio sin alteraciones. Corazón de tamaño normal. Grandes vasos mediastínicos de trayecto y calibre normal. No se observa linfonodos mediastínicos aumentados de tamaño. Esqueleto óseo torácico sin lesiones óseas traumáticas ni destructivas. Quistes tiroideos.
IMPRESIÓN DIAGNÓSTICA: Examen sin hallazgos de significado patológico.